Informe de TC de tórax

Descripción de hallazgos:
Examen técnicamente adecuado, con buena opacificación de la arteria pulmonar y sus ramas y de la aorta. No se observan defectos de llene en el árbol arterial pulmonar compatibles con trombos. Tronco de la arteria pulmonar de 22 mm de diámetro. Cámaras cardiacas de tamaño conservado, con relación VD/VI < 1. Tenue disminución de la captación de contraste de la pared lateral del VI, hallazgo que puede estar en contexto de cardiopatía isquémica aguda. Placas de ateroma parcialmente calcificadas en la aorta y coronarias. Grandes vasos mediastínicos sin alteraciones. No se observan linfonodos mediastínicos aumentados de tamaño. Superficies pleurales y pericardio sin alteraciones. Árbol traqueo-bronquial principal permeable. Pulmones adecuadamente insuflados, sin imágenes de condensación. Nódulo sólido con componente en vidrio esmerilado periférico de 12 mm, cuyo componente sólido mide 6 mm, en el segmento basal lateral del lóbulo inferior derecho. Esqueleto torácico con múltiples cambios degenerativos. Pequeña hernia hiatal por deslizamiento.

Impresión diagnóstica:
Examen sin hallazgos compatibles con síndrome aórtico agudo ni tromboembolismo pulmonar. Signos sugerentes de cardiopatía isquémica aguda del ventrículo izquierdo. Nódulo pulmonar derecho, se sugiere control. Ateromatosis aórtica y coronaria. Pequeña hernia hiatal.